Tomografía computada de tórax
Hallazgos: Árbol traqueo bronquial principal permeable. En ambos campos pulmonares se advierten numerosos nódulos, el de mayor tamaño corresponde a un nódulo de forma alargada, amelonado de 17 mm en el segmento basal antero medial del lóbulo inferior izquierdo. Escasos lesiones quísticas pulmonares. Voluminoso conglomerado de adenopatías confluentes subcarinal, que determina estenosis de ambas venas pulmonares inferiores, e impronta significativamente ambos bronquios fuentes, también hay extensión de esta masa hacia la región paratraqueal, ambos hilios y ventana aorto pulmonar. El esófago torácico se aprecia dilatado y con un nivel hidroaéreo en su tercio proximal, hacia distal sus bordes son indistintos respecto a la masa de adenopatías descritas. Aorta torácica con abundantes calcificaciones y placas ateromatosas en el arco. Arteria pulmonar de calibre normal. Corazón de tamaño normal. Derrame pericárdico leve. No observo derrame pleural.
Impresión: Voluminosa masa de adenopatías mediastínicas confluentes, con signos de invasión bronquial y estenosis de venas pulmonares secundaria. Dilatación del esófago torácico proximal probablemente por compresión debido a la masa descrita, si bien no se puede descartar por esta técnica invasión o la presencia de una lesión proliferativa de su tercio medio. Múltiples nódulos pulmonares, nódulo de mayor tamaño el lóbulo inferior izquierdo.